Hallazgos:
Árbol tráqueo-bronquial principal permeable. Nódulo de 3 mm en el segmento lateral del lobulo medio (im 63). Nódulo de 2 mm el lóbulo superior derecho (imagen 41) y nódulos de 2-3 mm en el lóbulo inferior derecho (imagen 57 y 78). No se observa focos de condensación. Superficies pleurales y pericardio sin alteraciones. Corazón de tamaño normal. Grandes vasos mediastínicos de calibre y trayecto conservados. No se observan linfonodos hiliares ni mediastínicos mayores a 10 mm. Esqueleto torácico sin lesiones destructivas. Reservorio subcutaneo pectoral izquierdo con cateter con extremo distal en vena braquiocefálica izquierda. Protesis mamaria izquierda y expansor de mama derecha.

Impresión diagnóstica:
Pequeños nódulos pulmonares de naturaleza indeterminada.